TC de tórax

Hallazgos:
Árbol tráqueo-bronquial principal permeable. Grandes vasos mediastínicos de trayecto y calibre normal. Pulmones bien insuflados, sin sombras de condensación. Nódulo de 8 mm. en el segmento basal medial del lóbulo inferior derecho. No se observa derrame pleural. No se observa linfonodos mediastínicos aumentados de tamaño. Corazón de tamaño normal. Cambios post tratamiento en mama derecha.

Impresión diagnóstica:
Nódulo pulmonar del lóbulo inferior del pulmón derecho.